Tomografía computada de tórax

Hallazgos:
Examen limitado por artefacto de movimiento y espiración del paciente Se observa opacificación de la arteria principal y hasta sus ramas secundarias, sin observan imágenes compatibles con trombos. Tronco de la arteria pulmonar de calibre normal, mide 2,8 cms. Traquea y bronquios principales permeables. Secreciones a nivel de la traquea Campos pulmonares bien expandidos . Foco de condensación apical derecho Leve aumento de la densidad del parénquima pulmonar en vidrio esmerilado que puede estar dado por congestión pulmonar o artefacto de movimiento Leve a moderado derrame pleural bilateral, mayor a izquierda, asociado a atelectasia pasiva de ambos lóbulos inferiores Cavidades cardiacas aumentadas de tamaño. Ateromatosis coronaria difusa. No se observa derrame pericárdico. No se observan adenopatías hiliares ni mediastínicas. Colección sub diafragmática izquierda de 7 x 7 cms de diámetro, en relación a esófago yeyuno anastomosis y sin Bario en su interior.

Impresión diagnóstica:
Examen negativo para TEP Foco de condensación pulmonar apical derecho Derrame pleural bilateral. Coleccion subdiafragmática izquierda.